TC DE TÓRAX
HALLAZGOS: Vía aérea traqueo-bronquial principal permeable. Pulmones insuflados, no se observan imágenes de condensación pulmonar, ni nódulos sospechosos. Superficies pleurales y pericárdicas sin alteraciones. Corazón de tamaño normal. Grandes vasos mediastínicos de tamaño y calibre normal. El tronco de la arteria pulmonar mide 27 mm. y la aorta ascendentes mide 35 mm. Pequeña calcificación en coronaria izquierda. No se observan linfonodos mediastínicos mayores a 10 mm. Esqueleto torácico sin lesiones destructivas. Dilatación esofágica a nivel vertebral de T5, con elemento de sutura metálico a derecha, sin cambios respecto a tomografías previas.
IMPRESIÓN: Dilatación esofágica post quirúrgica.